TC de tórax
Hallazgos: Árbol traqueo-bronquial principal permeable. No observan focos de condensación. Nódulos pulmonares sólidos, el mayor de 6 mm ubicado en la língula, sin cambios respecto a estudio previo (imágenes 105, 127, 142, 168, 203, 211). Enfisema centrolobulillar leve, sin cambios. Superficies pleurales y pericardio sin alteraciones. No se observan linfonodos mediastínicos mayores a 10 mm. No se observan masas en la ventana aorto pulmonar. Corazón de tamaño normal. Grandes vasos mediastínicos de trayecto y calibre normales. Placas ateromatosas calcificadas en la aorta. Esqueleto torácico sin lesiones óseas destructivas.
Impresión diagnóstica: Nódulos pulmonares estables.